TC DE TÓRAX

HALLAZGOS:
Vía aérea principal permeable. No se observan focos de condensación ni nódulos sospechosos. Engrosamiento intersticial peribroncovascular de predominio en las regiones medias e inferiores, engrosamiento septal bilateral difuso y tenues opacidades parcheadas en vidrio esmerilado, mayor que en estudio previo. Retículo subpleural con gradiente ápico-basal y bronquiolectasias por tracción. Trazas de enfisema centroacinar, sin cambios. Suturas metálicas en el pulmón derecho, sin cambios. Moderado derrame pleural bilateral no loculado, mayor a derecha. Corazón aumentado de tamaño. Ateromatosis coronaria. No se observa derrame pericárdico. El tronco de la arteria pulmonar mide 34 mm, sin cambios. Restantes grandes vasos mediastínicos de calibre normal. Ateromatosis aórtica y de vasos supraaórticos. Trombo no oclusivo en el aspecto distal de la vena subclavia derecha. Oclusión antigua que compromete los aspectos distal de las venas yugular interna y subclavia derechas y proximal de la vena braquiocefálica, con algunas colaterales. Adenopatías retrotraqueal, paratraqueales superiores e inferiores derechas y subcarinal de hasta 14 mm, sin cambios. No se observan lesiones óseas de aspecto agresivo. Fracturas antiguas costales bilaterales y clavicular izquierda, sin cambios. Pequeña hernia hiatal. Se ha retirado el catéter yugular derecho.

IMPRESIÓN:
Signos de edema pulmonar, de mayor cuantía. Moderado derrame pleural bilateral no loculado. Trombosis no oclusiva de vena subclavia derecha. Oclusión antigua no repermeabilizada de venas subclavia, yugular y braquicefálica derechas, con colaterales. Enfermedad pulmonar intersticial con elementos de fibrosis, sin variaciones. Cardiomegalia leve. Resto del estudio sin cambios.